Hallazgos:
Árbol tráqueo-bronquial principal permeable. Grandes vasos mediastínicos de trayecto normal. Aumento de calibre del tronco de la arteria pulmonar, mide 32 mm Corazón de tamaño globalmente aumentado con contenido hipodenso laminar apical que puede corresponder a un trombo crónico. Sin derrame pericárdico. Calcificaciones de las arterias coronarias. Pulmones bien insuflados. Actualmente los focos de condensación heterogéneos del lóbulo superior derecho y parte del lóbulo inferior derecho han disminuido de tamaño y densidad. No se logra visualizar la condensación anteriormente descrita en el lóbulo medio. Áreas de enfisema centrolobulillar en lóbulo superior izquierdo. No se observa derrame pleural. Linfonodos mediastínicos de menor tamaño que en examen previo, uno de ellos en localización paratraqueal inferior mide 7 mm de diámetro menor..

Impresión:
Control de tromboembolismo pulmonar, con menor tamaño de los focos de infarto anteriormente descritos. Cardiomegalia con trombo intracavitario en el VI. Aumento de calibre del tronco de la arteria pulmonar. Ateromatosis cálcica de arterias coronarias.